Informe de TC de tórax

Hallazgos:
Examen técnicamente adecuado, con buena opacificación de la arteria pulmonar y sus ramas. No se observan defectos de llene en el árbol arterial pulmonar compatibles con trombos. Tronco de la arteria pulmonar de 23 mm de diámetro. Cámaras cardiacas de tamaño conservado, con relación VD/VI < 1. Pericardio sin alteraciones. Calcificaciones en vasos coronarios. Grandes vasos mediastínicos de calibre y trayecto conservado. Ateromatosis parcialmente calcificada aórtica y de troncos supraaórticos. No se observan linfonodos mediastínicos aumentados de tamaño. Derrame pleural bilateral laminar. Vía aérea principal permeable. Atelectasias parciales de ambos lóbulos inferiores y algunas subsegmentarias en la língula. No se observan focos de condensación. Opacidades nodulares sólidas adyacentes a las cisuras (imagen 152 y 177), que pueden corresponder a linfonodos intrapulmonares. Esqueleto torácico sin lesiones destructivas evidentes. Foco esclerótico de la 9ª vértebra dorsal con densidad mayor 1150 UH, que pudiera corresponder un foco enostosis. Cambios degenerativos en la columna.

Impresión diagnóstica:
Examen sin evidencias de tromboembolismo pulmonar agudo. Derrame pleural bilateral laminar y atelectasias bibasales. Ateromatosis aortocoronaria y de vasos supraaórticos.